Tomografía computada de tórax
Hallazgos: Arbol traqueo-bronquial principal permeable. No se observan focos de condensación ni nódulos de aspecto sospechoso. Pequeño nódulo de 4 mm de naturaleza inespecífica en el segmento anterior del lóbulo superior izquierdo. Vasos mediastínicos de trayecto y calibre normales. Corazón de tamaño normal. No se observa derrame pleural ni pericárdico. No se identifican linfonodos mediastínicos aumentados de tamaño.
Impresión: Pequeño nódulo izquierdo de naturaleza indeterminada.